Informe de TC de tórax
Descripción de hallazgos: Árbol traquobronquial principal permeable. Alteración pulmonar difusa caracterizada por opacidades centrolobulillares en vidrio esmerilado asociado a trazas de enfisema de predominio en lóbulos superiores. Pulmones adecuadamente insuflados. Nódulo pulmonar sólido de 3 mm en el segmento apicoposterior del lóbulo superior izquierdo (imagen 33). Pequeña atelectasia subsegmentaria apical derecha. No se observan focos de condensación. Superficies pleurales y pericardio sin alteraciones. Corazón de tamaño normal. Grandes vasos mediastínicos de trayecto y calibre normales. No se observan adenopatías hiliares o mediastínicas. Nódulo hipodenso tiroideo izquierdo de 38 mm. que determina cierta desviación de la tráquea hacia la derecha. Adenopatías cervicales inferiores adyacentes a la lesión descrita, de hasta 10 mm de eje menor. Esqueleto torácico sin lesiones.
Impresión: Nódulo tiroideo izquierdo y adenopatías adyacentes, compatible con el diagnóstico de referencia. Nódulo pulmonar del lóbulo superior izquierdo de naturaleza indeterminada. Signos de bronquiolitis respiratoria y leve enfisema, entidades vinculadas al hábito tabáquico.